Tomografía computada de tórax
Hallazgos: Tráqueo y bronquios permeables, de calibre conservado. Moderado derrame pleural bilateral, homogéneo, con densidad de líquido, sin evidencias de engrosamiento pleural. No se observan focos de condensación ni nódulos pulmonares. Masa mediastínica anterior que rodea las estructuras vasculares con signos de obstrucción completa e invasión de la vena cava superior y el tronco braquio cefálico. Importante circulación colateral a través de la pared torácica y del sistema de las ácigos. Grandes vasos arteriales de calibre conservado. Corazón de tamaño normal. Moderado derrame pericárdico. No se identifican lesiones óseas destructivas.
Impresión: Masa mediastínica anterior de aspecto neoplásico, posiblemente linfoma con signos de compromiso de la vena cava superior. Importante circulación colateral. Moderado derrame pericárdico. Moderado derrame pleural bilateral.